Informe de TC de tórax
Hallazgos: Tráquea y bronquios principales permeables. Impactaciones mucosas en la vía aérea distal. No se observa imagen de condensación. Nódulos pulmonares de 3 mm en segmento basal posterior del lóbulo inferior derecho (imagen 161, SE 2) y de 4 mm en el mismo segmento (imagen 239, SE 3). En el campo pulmonar izquierdo se aprecia nódulos de 2 mm (imagen 86) en el lóbulo superior. Tenues densidades micronodulares periféricas mal definidas en los lóbulos superiores. Superficies pleurales y pericárdica sin alteraciones. Corazón de tamaño normal. Grandes vasos mediastínicos de trayecto y calibre normal. No se observa linfonodos mediastínicos aumentado de tamaño. No hay evidencia de lesiones óseas traumáticas ni destructivas.
Impresión: Pequeños nódulos pulmonares de naturaleza indeterminada. Signos de bronquiolitis respiratoria en lóbulos superiores, posiblemente en relación con hábito tabáquico.